TC de tórax

Hallazgos:
Examen técnicamente adecuado, con buena opacificación de la arteria pulmonar y sus ramas. No se identifican defectos de lleno sugerentes de trombos. Leve aumento de tamaño del VI, con relación VD/VI < 1. No se observa derrame pericárdico. Tronco de la arteria pulmonar de 23 mm de diámetro. Grandes vasos mediastínicos sin alteraciones. No se observan linfonodos mediastínicos aumentados de tamaño. Derrame pleural laminar a izquierda, de menor cuantía. Árbol traqueo-bronquial principal permeable. Atelectasias subsegmentarias bibasales. No se observan focos de condensación ni nódulos sospechosos. Agrupación de pequeñas bronquiectasias quísticas aisladas en lóbulo medio. No se observan adenopatías mediastínicas, hiliares ni axilares. No se observa lesiones óseas destructivas. Porciones visibles del abdomen y impresiona existir colección líquida de 25 mm adyacente la cola pancreática, de mayor magnitud respecto a estudio previo, con extremo distal del tubo de drenaje adyacente.

Impresión diagnóstica:
Examen negativo para tromboembolismo pulmonar. Bronquiectasias quísticas aisladas en lóbulo medio. Leve dilatación del VI. Derrame pleural laminar izquierdo, de menor cuantía respecto a estudio previo. Colección adyacente a la cola pancreática.